HALLAZGOS:
Se obtuvo buena representación del tronco y las ramas de la arteria pulmonar. Múltiples defectos de llenado parcial sugerentes de trombos a nivel interlobar derecho, segmentarios basales y supero anterior derecho. A izquierda en segmento ápicoposterior y basales segmentarios posterior y lateral. Calibre del tronco de la arteria pulmonar alcanza 28 cm. La relación entre el diámetro del ventrículo derecho y el ventrículo izquierdo es menor a 1. No se observa derrame pericárdico Mínimo derrame pleural a derecha. Condensación basal lateral derecha. Bronquiectasias en língula. El calibre de las arterias bronquiales se encuentra dentro de lo normal. Adenopatía pretraqueales y paratraqueales izquierdas. Nódulos tiroideos derechos.

IMPRESIÓN:
Signos de tromboembolismo masivo, con leve hipertensión pulmonar. Bronquiectasias en língula. Mínimo derrame pleural a derecha. Nódulos tiroideos derechos.